Informe de TC de tórax

Antecedentes clínicos:
Fiebre de origen desconocido, control. Se compara con examen del 14 de septiembre de 2017.

Hallazgos:
Vía aérea principal permeable. Ha disminuido de tamaño significativamente el foco de condensación del lóbulo superior derecho, que compromete los segmentos apical y posterior, sin embargo, presenta aún pequeñas imágenes cavitadas en su interior. No se observa otros focos de condensación. También persiste la imagen cistoidea de pared fina perihiliar derecha de aproximadamente 45 mm. No se observa nódulos sospechosos. No se identifica derrame pleural. Grandes vasos mediastínicos permeables y calibre conservado, con calcificaciones parietales aórticas. Corazón de tamaño normal, sin derrame pericárdico. Calcificaciones coronarias No se observa adenopatías mediastínicas. Pequeño linfonodos hiliares derechos de hasta 10 mm. Esqueleto torácico sin lesiones traumáticas o infiltrativas.

Impresión:
Neumonía cavitada del lóbulo superior derecho, de menor tamaño que en examen previo. Ateromatosis aortocoronaria.